TC DE TÓRAX

DESCRIPCIÓN DE HALLAZGOS:
En el territorio vascular pulmonar no se observan defectos de llene que sugieran tromboembolismo. Aumento de calibre del tronco de la arteria pulmonar, mide 34 mm. Corazón de tamaño normal. La relación ventrículo derecho- ventrículo izquierdo es menor de 1. Calcificaciones en el anillo de la válvula mitral. Arterio-esclerosis aórtica que se distribuye principalmente en el cayado y aorta descendente. No se observan trombos en la pared. Calcificaciones parietales en arterias coronarias. Linfonodos hiliares y mediastínicos de tamaño normal. Tráquea y bronquios permeables, de calibre conservado. Bandas atelectásicas subsegmentarias basales bilaterales. No se observa derrame pleural.

IMPRESIÓN DIAGNÓSTICA:
Examen sin hallazgos sugerentes de tromboembolismo pulmonar . Aumento de calibre del tronco de la arteria pulmonar. Arterio-esclerosis aórtica y coronaria.